Tomografía computada de tórax
Hallazgos: Árbol traqueo-bronquial principal permeable. Atelectasias subsegmentarias basales de los lóbulos inferiores, mayor a derecha. Nódulos pulmonares sólidos de 5 mm en el segmento basal lateral del lóbulo inferior izquierdo (imagen 263) y 4 mm en el segmento basal anterior del lóbulo inferior izquierdo (imagen 202); nódulo de 3 mm en el mismo segmento (imagen 200). Tenues densidades centrolobulillares en esmerilado en el segmento posterior del lóbulo superior derecho, posiblemente inflamatorias.. Calcificación pleural derecha. Derrame pleural laminar bilateral. Pericardio fino. Corazón de tamaño normal. Grandes vasos mediastínicos de trayecto y calibre normales. No se observan linfonodos mediastínicos, hiliares ni axilares aumentados de tamaño. Linfonodos hiliares derechos calcificados. Esqueleto torácico sin lesiones infiltrativas.
Impresión diagnóstica: Nódulos pulmonares bilaterales de naturaleza indeterminada. Derrame pleural laminar bilateral.